Hallazgos:
Se logra adecuado contraste a nivel de la arteria pulmonar y sus ramas segmentarias. Defectos de llene correspondientes a trombo en arteria pulmonar derecha y sus ramas interlobar y segmentaria del lóbulo medio e inferior derecho y para los segmentos apical y posterior del lóbulo superior. Trombo en arteria pulmonar izquierda del segmento ápico-posterior, anterior y lingular del lóbulo superior izquierdo y para el segmento basal posterior y lateral en lóbulo inferior izquierdo, sin cambios respecto a examen previo. Arteria pulmonar a nivel de la bifurcación muestra un calibre de hasta 31 mm. Cámaras cardiacas de tamaño normal con leve desviación del septo a izquierda y relación VD/VI mayor a 1. Leve derrame pericárdico. Arbol traqueobronquial principal permeable. Pulmones adecuadamente insuflados con focos de condensación hipodensos en los segmentos apical y posterior del lóbulo superior derecho y anterior y lateral del lóbulo inferior derecho. También se observa foco de condensación en cuña en el segmento posterior del lóbulo inferior izquierdo, todos ellos compatibles con infarto pulmonar. Leve derrame pleural derecho, asociado a foco de condensación de aspecto atelectásico. No se observa derrame pleural a izquierda. No se observan linfonodos mediastínicos aumentados de tamaño.

Impresión:
Tromboembolismo pulmonar masivo con signos de sobrecarga ventricular derecha sin cambios significativos respecto a examen previo. Han aparecido nuevos focos de condensación en el lóbulo superior derecho y en el lóbulo inferior derecho compatibles con infarto pulmonar. Leve derrame pleural derecho. Resto del examen sin cambios significativos.